HALLAZGOS:
Tubo traqueal con extremo distal en el bronquio fuente derecho. Bronquios segmentarios bilaterales, de predominio en el pulmón izquierdo, presentan contenido con densidad de partes blandas. Disminución de volumen secundaria a atelectasia de gran parte del pulmón izquierdo. Atelectasias subsegmentarias del pulmón derecho de predominio en el lóbulo medio e inferior. Parénquima pulmonar con algunos quistes y áreas parcheadas de opacidades en vidrio esmerilado a derecha, inespecíficas. No se identifican focos de condensación. Leve derrame pleural derecho. Cardiomegalia. Sin derrame pericárdico. Tronco de la arteria pulmonar mide 33 mm de calibre. Aorta de calibre normal. Ateromatosis aorta coronaria. No se observan linfonodos mediastínico mayores de 10 mm. Espondilosis dorsal multisegmentaria, con acuñamiento del cuerpo vertebral L1.

IMPRESIÓN:
Intubación monobronquial derecha. Atelectasia de gran parte del pulmón izquierdo, con presencia de contenido endobronquial bilateral. Leve derrame pleural derecho. Cardiomegalia. Dilatación del tronco de la arteria pulmonar, lo cual puede estar en contexto de hipertensión pulmonar. Acuñamiento del cuerpo vertebral de L1.